Tomografía computada de tórax

Hallazgos:
Árbol traqueo-bronquial principal permeable. Enfisema centrolobulillar tenue, mayor en las regiones superiores. Sin imágenes de condensación. Nódulo sólido de 4 mm en segmento superior del mismo lóbulo (imagen 249). Nódulo sub-sólido de 4 mm en segmento superior del lóbulo inferior derecho (imagen 272). Leve engrosamiento pleural y múltiples placas pleurales bilaterales y en pleura diafragmática, algunas de ellas parcialmente calcificadas, de entre 5 y 25 mm. de longitud Superficie pericárdica sin alteraciones. Corazón de tamaño normal. Grandes vasos mediastínicos de trayecto y calibre normales. Placas ateromatosas en aorta, algunas calcificadas. Linfonodo para esofágico de 8 mm y paracardiaco derecho de 6 mm. No se observa linfonodos mediastínicos aumentados de tamaño. Esqueleto torácico sin lesiones destructivas. Cambios degenerativos vertebrales dorsales y calcificación del ligamento longitudinal anterior.

Impresión diagnóstica:
Pequeños nódulos pulmonares inespecíficos. Placas pleurales bilaterales compatibles con enfermedad pleural relacionada al asbesto. Enfisema pulmonar. Ateromatosis aórtica.